Informe de TC de tórax

Descripción de hallazgos:
Fracturas costales izquierdas y de clavícula izquierda. Tráquea y bronquios permeables. Dilatación bronquial cilíndrica en el lóbulo superior derecho. Signos de enfermedad pulmonar intersticial caracterizada por opacidades lineales subpleurales, opacidades en vidrio esmerilado de predominio periférico y bronquiectasias por tracción, principalmente en los lóbulos inferiores. Bandas atelectásicas basales izquierdas. Condensación subpleural basal posterior izquierda. No se observa derrame pleural. La aorta ascendente mide 41 mm y la descendente 29 mm. El tronco de la arteria pulmonar mide 30 mm. Corazón de tamaño normal. Calcificaciones parietales aórticas, en arterias coronarias y en la válvula áortica. Pericardio normal. Nódulo espontáneamente hiperdenso en el riñón izquierdo de 21 mm. Disminución de altura del cuerpo vertebral de T11

Impresión:
· Fracturas costales izquierdas y de clavícula. · Leve condensación subpleural izquierda, compatible con contusión pulmonar. · Signo de enfermedad pulmonar intersticial con rasgos de fibrosis. · Bronquiectasias en el lóbulo superior derecho. · Ateromatosis aórtica y de arterias coronarias. · Aplastamiento parcial del cuerpo vertebral de T11.